TC de tórax

Descripción de hallazgos:
Árbol traqueo-bronquial principal permeable. Como variante anatómica se identifica cisura accesoria del lóbulo superior izquierdo. Quiste pulmonar de 9 mm, en el segmento medial del lóbulo medio (Serie 1, imagen 168) No se observan imágenes de condensación, Múltiples micronódulos bilaterales de distribución perilinfática, con predominio hacia los segmentos anteriores y posteriores de los lóbulos superiores, más acentuado a derecha. Algunos nódulos sólidos bien delimitados en ambos campos pulmonares, también de predominio superior, algunos de ellos pericisurales, el de mayor tamaño mide 7 mm en el segmento lingular superior (serie 1, imagen 161). Pequeño nódulo completamente calcificado en el segmento medial del lóbulo medio, benigno. No se observa derrame pleural ni pericárdico. Corazón de tamaño normal. Grandes vasos mediastínicos de trayecto y calibre conservados. Múltiples adenopatías mediastínicas e hiliares bilaterales, de hasta 20 mm, discretamente asimétricas, con mayor compromiso del hilio derecho. Algunos linfonodos mediastínicos densamente calcificados. Esqueleto torácico sin lesiones traumáticas ni infiltrativas evidentes. Leves cambios degenerativos de la columna dorsal,

Impresión:
Compromiso micronodular pulmonar bilateral perilinfático, asociado a adenopatías hiliares y mediastínicas bilaterales, compatible con enfermedad granulomatosa. Considerar dentro de los diagnósticos diferenciales, como primera posibilidad sarcoidosis.